HALLAZGOS:
Árbol traqueobronquial principal permeable, de calibre normal. Pulmones adecuadamente insuflados. Han desaparecido los focos de condensación y las opacidades en vidrio esmerilado bilaterales, en su lugar quedan algunas bandas pleuroparenquimatosas, que comprometen preferentemente los lóbulos superiores, mayor a derecha. Superficies pleurales y pericardio sin alteraciones. Corazón de tamaño normal. Calcificaciones coronarias. Grandes vasos mediastínicos de calibre y trayecto normales. El tronco de la arteria pulmonar mide 27 mm. Leve ateromatosis cálcica del arco aórtico. No se observan linfonodos mediastínicos aumentados de tamaño. No se identifican lesiones óseas de aspecto agresivo. Disminución difusa de la densidad hepática, compatible con esteatosis.

IMPRESIÓN:
Bandas pleuroparenquimatosas bilaterales de aspecto residual de neumonía por COVID 19. Ateromatosis aortocoronaria.